TC de tórax

Hallazgos:
Vía aérea principal permeable. La tráquea en sus tercios superior y medio se encuentra disminuida de calibre y desplazada hacia la izquierda por aumento de tamaño la glándula tiroides, a expensas de un gran nódulo con realce heterogéneo en el lóbulo derecho de aproximadamente 45 mm en el plano axial, que se extiende al mediastino superior. También hay un nódulo hipodenso con calcificaciones gruesas en el lóbulo tiroideo izquierdo, mide 14 mm. No se observa focos de condensación ni nódulos pulmonares sospechosos. No se observa derrame pleural. Grandes vasos mediastínicos permeables y de calibre conservado. Placas de ateroma parcialmente calcificadas parietales aórticas. Corazón de tamaño normal. No se observa derrame pericárdico. Linfonodos mediastínicos de tamaño normal. Hernia diafragmática posterior derecha con contenido adiposo. Esqueleto torácico sin lesiones destructivas.

Impresión diagnóstica:
Bocio nodular endotorácico. Ateromatosis aórtica.